Tomografía computada de tórax
Descripción de hallazgos: Árbol traqueo-bronquial principal permeable, con algunos fenómenos de impactación mucosa periféricos en lóbulos superiores. Pulmones sin imágenes de condensación. Opacidad nodular en vidrio esmerilado de 11 mm en el segmento apical del lóbulo superior derecho (imagen 93). Nódulos pulmonar subpleurales sólidos de 3 mm en lóbulos superiores (imagen 79). Pequeños nódulos pulmonares calcificados bilaterales, benignos. Superficies pleurales y pericárdica sin alteraciones. Corazón de tamaño normal. Leve dilatación del arco aórtico de hasta 35 mm. Resto de los grandes vasos mediastínicos de trayecto y calibre normales. Ateromatosis calcificada aortocoronaria y de troncos supraaórticos. No se observa linfonodos mediastínicos aumentados de tamaño. Esqueleto torácico sin lesiones traumáticas ni infiltrativas evidentes. Aumento de la cifosis dorsal, con menor densidad del esqueleto óseo torácico. Fracturas por insuficiencia de las plataformas vertebrales inferior de T12 y superior de L1, de aspecto crónico. Lesiones escleróticas en los cuerpos vertebrales C6, C7 y T11, la mayor de ellas de 12 mm en T11. Pequeñas calcificaciones mamarias bilaterales.
Impresión: Pequeños nódulos subpleurales en los lóbulos superiores y nódulo subsólido del lóbulo superior derecho, de naturaleza indeterminada. Ateromatosis calcificada aortocoronaria y de troncos supraaórticos. Fracturas por insuficiencia vertebrales dorsolumbares. Leve dilatación del arco aórtico.